Informe de TC de tórax
Hallazgos: Traquea y bronquios principales permeables. Tubo endotraqueal con extremo a 3.4 cm de la carina. Extensos focos de condensación bilaterales que comprometen ambos lóbulos superiores e inferiores, con imágenes en vidrio esmerilado en ambos lóbulos superiores, mayor a derecha. Se observa relativo respeto del lóbulo medio. Atelectasias subsegmentarias en segmentos basales del lóbulo inferior izquierdo. No se observa derrame pleural. Grandes vasos mediastínicos de calibre y trayecto conservados. Corazón de tamaño normal. No se observa derrame pericárdico. Esófago normosituado, con sonda enteral en su interior. Adenopatías mediastínicas altas, pretraqueales y subcarinales de hasta 10mm Estructuras óseas de aspecto normal.
Impresión: Extensos focos de condensación bilaterales. Adenopatías mediastínicas.